TC de tórax
Hallazgos: Árbol traqueobronquial principal permeable. Leve dilatación bronquial cilíndrica bibasal. Bandas parenquimatosas asociadas a bronquiectasias por tracción en los segmentos apicales, LM y segmento basal posterior y lateral del LII, de aspecto cicatricial. Atelectasias parenquimatosas residuales basales. Signos de hiperinsuflación y zonas de baja densidad en el parénquima que sugiere cambios obstructivos de la vía aérea distal. No se observan focos de condensación ni nódulos sospechosos. Superficies pleurales y pericardio sin alteraciones. Corazón de tamaño normal. Dilatación aneurismática de la aorta ascendente, de morfología fusiforme, de hasta 51 mm que se extiende desde la unión sino-tubular, sin variaciones significativos con respecto a estudio previo. Resto de la aorta torácica es de calibre y trayecto. Leve ateromatosis aórtica parcialmente calcificada. Tronco de la arteria pulmonar de calibre normal, mide 22 mm. Persiste leve dilatación de arterias bronquiales provenientes desde arco aórtico y aorta descendente. No se identifica linfonodos mediastínicos mayores de 10 mm. Esqueleto torácico sin lesiones destructivas. Espondilosis de columna dorsal. Lesión de estirpe lipomatosa en el espesor del músculo dorsal ancho izquierdo, sin cambios.
Impresión: Cicatrices parenquimatosas bilaterales, posiblemente secuelas de una TBC. Signos sospechosos de bronquiolitis constrictiva. Aneurisma fusiforme de la aorta ascendente que compromete la región tubular, sin variaciones significativos respecto a estudio previo. Resto sin cambios.